Descripción de hallazgos:
Se logra adecuado contraste a nivel de arteria pulmonar y ramas segmentarias. No se observan defectos de llene sugerentes de trombos. Arteria pulmonar a nivel de la bifurcación de calibre normal. Cámaras cardiacas de tamaño normal, sin desviación de septo y con relación VD/VI menor a 1. Árbol tráqueo-bronquial principal permeable. Grandes vasos mediastínicos de trayecto y calibre normal. Calcificaciones parietales en arterias coronarias. Pulmones hipoinsuflados, con focos de atelectasias subsegmentarias bibasales. Como variante se observa una cisura ácigos. Leve derrame pleural izquierdo No se observa linfonodos mediastínicos aumentados de tamaño. DAI en región pectoral izquierda con extremos distales en aurícula y ventrículo derecho, y pared ventricular derecha a través de seno coronario. Colección subcutánea de bordes bien definidos a nivel de la región pectoral derecha, de 41 x 19 x 40mm.

Impresión:
Examen sin signos para tromboembolismo pulmonar. Focos de atelectasias subsegmentarias bibasales. Leve derrame pleural izquierdo Colección subcutánea a nivel de la región pectoral derecha.